Hallazgos:
Examen técnicamente adecuado, con buena opacificación de la arteria pulmonar y sus ramas. No se observan defectos de llene en el árbol arterial pulmonar sugerente de trombos. Tronco de la arteria pulmonar mide 27 mm de diámetro. Cámaras cardíacas de relación VD/VI de 1.06. Aorta ascendente, porciones visibles de la descendente y cayado de calibre conservado, sin dilataciones ni flap de disección. No se observan linfonodos mediastínicos aumentados de tamaño. No se observa derrame pleural. Superficie pericárdica sin alteraciones. Árbol traqueobronquial principal permeable. Pulmones hipoinsuflados. No se observan focos de condensación. Leve enfisema pulmonar de predominio paraseptal. No se identifica nódulos sospechosos. En el quinto arco costal izquierdo, lateral a la línea medioclavicular, se observa lesión osteolítica bordes geográficos con compromiso ambas corticales mide 19 mm de longitud. No se observa aumento de las partes blandas adyacentes. Columna dorsal sin lesiones destructivas. Divertículo de colon transverso sin signos de complicación.

Impresión:
No se observan signos de TEP ni SAA. Lesión osteolítica en el quinto arco costal izquierdo de origen indeterminado. Dilatación leve del ventrículo derecho.